Descripción de hallazgos:
Artefacto por movimiento respiratorio, lo que limita la evaluación de la imagen. Árbol tráqueo-bronquial principal permeable. Bronquiectasias cilíndricas en el segmentario apical del lóbulo inferior derecho. No se observa focos de condensación. Atelectasia subsegmentaria en segmento apical del lóbulo inferior derecho. Tenues opacidades reticulares basales periféricas mayores a derecha. Pequeño nódulo de 4 mm en el segmento basal posterior del lóbulo inferior izquierdo subpleural (imagen 229). No se observa derrame pleural ni neumotórax. Corazón de tamaño normal. No se observa derrame pericárdico. Grandes vasos mediastínicos de trayecto y calibre normales. Ateromatosis aorto-coronaria y en el origen de la carótida común izquierda. No se observa linfonodos mediastínicos ni hiliares aumentados de tamaño. Nódulo calcificado en la porción posterior del lóbulo tiroideo derecho de 15 mm, con centro hipodenso. Cambios degenerativos de la columna tóraco-lumbar. No se observa lesiones óseas traumáticas ni destructivas.

Impresión diagnóstica:
Pequeño nódulo pulmonar basal izquierdo de naturaleza indeterminada. Opacidades reticulares bibasales que pudieran estar en el contexto de enfermedad pulmonar intersticial inicial. Bronquiectasias en el lóbulo inferior derecho. Ateromatosis aortocoronaria. Nódulo tiroideo derecho.